Tomografía computada de tórax

Descripción de hallazgos:
Árbol tráqueo-bronquial principal permeable, con algunos signos de impactación mucosa para los bronquios de segmentos apicales. Mo se observan imágenes de condensación. Nódulo sólido subcisural de 7 mm en el segmento medial del lóbulo medio (imagen 188) con respecto linfonodos intrapulmonar. Atelectasias subsegmentarias bibasales. Grandes vasos mediastínicos de trayecto y calibre normal. Corazón de tamaño normal. Prótesis valvular mitral. No se observa derrame pleural ni neumotórax. No se observa linfonodos mediastínicos ni hiliares aumentados de tamaño. No se observan lesiones óseas traumáticas ni destructivas. Nódulo tiroideo derecho de 13mm, heterogéneo. Alambres de esternotomía alineados y continuos.

Impresión:
Nódulo tiroideo derecho. No se observan otros hallazgos significativos.